HALLAZGOS: Traquea y bronquios principales permeables, de calibre conservado. Múltiples quistes de pared fina, en ambos campos pulmonares, de hasta 17 mm, sin cambios respecto a examen previo. No se observan nódulos. Vasos mediastínicos de calibre conservado. La arteria pulmonar mide 23 mm, la aorta ascendente 27 mm y la descendente 21 mm. No se observan linfonodos mediastínicos, hiliares ni parietales aumentados de tamaño. Pleura y pericardio sin alteraciones. Corazón de tamaño normal. Estructura ósea sin alteraciones. IMRESION TOMOGRAFICA. Implantes pulmonares con degeneración quística, sin cambios.